Informe de TC de tórax

Hallazgos:
Se obtuvo adecuada representación del tronco y las ramas de la arteria pulmonar. El tronco de la arteria pulmonar mide 2.7 cm. Hay defectos de llene comprometiendo la rama interlobar a ambos lados, con extensión a las ramas segmentarias de ambos lóbulos inferiores. La relación de diámetro entre ventrículo derecho y ventrículo izquierdo es menor a 1. En este estudio no gatillado no identifico lesiones tumorales intraventriculares. Aorta torácica de calibre normal. Extensa área de relleno alveolar hipodensa en lóbulo inferior izquierdo, compatible con infarto pulmonar, también hay pequeñas áreas periféricas en lóbulo inferior derecho, con similares características. No observo masas pulmonares. Derrame pleural leve a izquierda.

Impresión:
Tromboembolismo pulmonar bilateral, infartos pulmonares en ambos lóbulos inferiores, mayor a izquierda, donde se asocia a derrame pleural.